TC de tórax

Hallazgos:
Árbol traqueo-bronquial principal permeable. Cambios postquirúrgicos de lobectomía inferior izquierda, sin cambios. Han disminuido las opacidades centrolobulillares en vidrio esmerilado del LSD, sin embargo, han aumentado las del LID. No se observa focos de condensación. Fina banda atelectásica o cicatricial basal izquierda, sin cambios. No han aparecido nódulos de aspecto sospechoso. Corazón aumentado de tamaño. No se observa derrame pericárdico. No han aparecido adenopatías mediastínicas. No se observa lesiones óseas infiltrativas. Tornillos en la cabeza humeral derecha. Pequeña hernia hiatal por deslizamiento. Quistes hepáticos.

Impresión diagnóstica:
Aumento de las opacidades en vidrio esmerilado del LID y regresión parcial de las del LSD. La etiología más probable es inflamatoria. Cardiomegalia.